TC DE TÓRAX
HALLAZGOS: Vía aérea principal permeable. Tubo traqueal a 24 mm de la carina. Dilatación bronquial bilateral difusa, que ya estaba presente en examen previo, ahora algo mayor. Ha aumentado el compromiso pulmonar bilateral difuso, principalmente a expensas del vidrio esmerilado de los lóbulos inferiores y también han aparecido focos de condensación en las regiones anteriores y anterolaterales de los lóbulos superiores y lóbulo medio, estos nuevos focos sin significativa distorsión de arquitectura pulmonar. Se han resuelto los focos de condensación periféricos posteriores de los lóbulos inferiores pero han aparecido otros similares en las regiones anteriores. Disminución de volumen de los lóbulos inferiores. Algunas opacidades nodulares periféricas de distribución centrolobulillar en el segmento basal posterior del lóbulo inferior izquierdo. No ha aparecido neumotórax ni derrame pleural. Grandes vasos mediastínicos de calibre conservado. Calcificaciones parietales aórticas. Corazón de tamaño normal. Calcificaciones en arterias coronarias. No se observa derrame pericárdico. Catéter yugular derecho con extremo distal en vena cava superior. Sonda enteral avanzada a fondo gástrico. No se observan lesiones óseas de carácter agresivo, tampoco adenopatías.
IMPRESIÓN: Aumento del compromiso pulmonar bilateral. Ateromatosis aortocoronaria.